Informe de TC de tórax
Hallazgos: La masa mediastínica ha disminuído discretamente de tamaño, mide 9,2 x 8,7 x 12,6 cm, en los diámetros en que fue medido previamente. Por su arquitectura interna, es heterogénea, con algunas áreas de menor densidad. Las relaciones de esta masa no han variado significativamente. Han regresado las adenopatías mamarias derechas visualizadas en el estudio previo. Leve engrosamiento pleural del hemitórax izquierdo, a la altura del arco aórtico, lo que se observaba en examen anterior y no presenta variación. En el parénquima, persiste la condensación en el segmento ápico-posterior del lóbulo superior izquierdo, asociado a disminución de volumen y nódulos en la periferia. También se observan algunos nódulos en el segmento apical del lóbulo superior derecho y han aparecido tenues aumentos de densidad en vidrio esmerilado, de distribución peribronquial en el segmento posterior del lóbulo superior derecho y segmento apical del inferior. No se observa derrame pleural. Ascenso del hemidiafragma izquierdo, asociado a atelectasia del lóbulo inferior.
Impresión: Control timoma en tratamiento, con leve disminución de tamaño al comparar con estudio anterior. Persiste la condensación en el lóbulo superior izquierdo y pequeños nódulos adyacentes, asociado actualmente también a focos de aumento de densidad en vidrio esmerilado en el lóbulo superior derecho y también algunos pequeños nódulos de similares características, hallazgos que plantean la posibilidad de compromiso pulmonar de su enfermedad de base habiéndose descartado una enfermedad infecciosa.